Tomografía computada de tórax

Hallazgos:
Árbol traqueo-bronquial principal permeable. Pulmones adecuadamente insuflados, sin imágenes de condensación ni nódulos. Cicatriz parenquimatosa en el lóbulo superior derecho. Superficies pleurales y pericardio sin alteraciones. Corazón de tamaño normal. Grandes vasos mediastínicos de trayecto y calibre normales. No se observan linfonodos mediastínicos aumentados de tamaño. Pequeño hemangioma del cuerpo vertebral de T5 y foco de enostosis en el cuerpo T6. El resto del esqueleto torácico sin lesiones.

Impresión:
Examen sin hallazgos significativos.